Informe de TC de tórax
Descripción de hallazgos: Examen técnicamente adecuado, con buena opacificación de la arteria pulmonar y sus ramas. No se observa defectos de llenado sugerentes de trombos. Tronco de la arteria pulmonar mide 28 mm, de menor calibre. Se ha retirado el catéter venoso central. Dilatación del VD, con relación VD/VI cercana a 1 y rectificación del septum IV. Pericardio fino. Menor tamaño de las adenopatías mediastínicas, actualmente menor a 10 mm. Superficies pleurales sin alteraciones. Vía aérea central permeable. Regresión parcial del compromiso parenquimatoso pulmonar, con leve menor extensión y significativa menor densidad de las condensaciones, actualmente corresponden en su mayoría a vidrio esmerilado. Persiste la distorsión de la arquitectura. Leve enfisema paraseptal. Resto sin cambios.
Impresión: Sin evidencia de tromboembolismo pulmonar. Significativa menor densidad y leve menor extensión de los focos neumónicos, persistiendo signos de organización. Signos de sobrecarga ventricular derecha. Resolución del derrame pericárdico. Resto sin cambios significativos que consignar.